Tomografía computada de tórax
Descripción de hallazgos: Arteria pulmonar y sus ramas lobares y segmentarias permeables, de calibre y trayecto conservados, sin imágenes intraluminales sugerentes de trombos. Aorta de trayecto y calibre normales Cavidades cardíacas de características habituales. No observo linfonodos mediastinicos aumentados de tamaño. Tráquea y bronquios principales permeables. Aorta y ambas iliacas con placas de ateromatosis calcica. Aorta infrarrenal con dilatación sacular de hasta 5.2 cm de diámetro anteroposterior y 8 cm. de longitud que se extiende hasta la bifurcación aorto iliaca con trombosis mural. Nace aproximadamente a 5.5 cm.del nacimiento de arterias renales. Tronco celiaco de adecuada morfología, con sus ramas hepáticas y esplénicas de calibre normal. Arteria mesenterica superior e inferior de adecuado calibre y permeables. Arterias renales de adecuada morfología y calibre, permeables.
Impresión: Aneurisma áortico infrarrenal de gran calibre, con trombosis mural. Enfermedad ateromatosa aorto iliaca.